TC de tórax

Hallazgos:
Vía aérea central permeable. No se observa focos de condensación ni nódulos pulmonares sospechos. Linfonodo intrapulmonar pericisural derecho sin cambios (imagen 148). Finas bandas atelectásicas bibasales. Superficies pleurales sin alteraciones. Corazón de tamaño normal. Calcificaciones coronarias. Pericardio fino. Grandes vasos mediastínicos permeables y de calibre normal. Linfonodos mediastínicos de tamaño conservado. Reservorio de quimioterapia prepectoral derecho con extremo distal del catéter en vena cava superior. No se observan lesiones óseas de aspecto agresivo.

Impresión:
Sin evidencia de diseminación torácica. Resto sin cambios significativos que consignar.